TC de tórax

Antecedentes clínicos de trasplante hepático. Sepsis. Se dispone de tomografía computada del 11 de julio del 2018 para comparar. Hallazgos. Tráquea y bronquios de calibre normal, permeables. Leve derrame pleural bilateral. No se observan realce pleural. Atelectasia parcial de lóbulos inferiores. Bandas atelectásicas en lóbulo medio, sin variación. No se han agregado lesiones nodulares pulmonares ni áreas de condensación. Corazón de tamaño normal. Arteria pulmonar de calibre conservado. Aorta de calibre normal. Leve dilatación y contenido hipodenso central en el lumen de la vena yugular interna derecha. Algunos linfonodos mediastínicos y en cadena mamaria interna derecha levemente aumentados de tamaño, sin cambios. Se ha instalado catéter epicutáneo derecho con extremo distal en vena cava superior. Se ha instalado sonda al interior del esófago con tramo distal en cámara gástrica. No se han agregado lesiones óseas destructivas.

Impresión:
Leve derrame pleural bilateral. Trombosis venosa profunda parcial de aspecto reciente yugular interna derecha.